TC de tórax

Hallazgos:
Árbol traqueobronquial principal permeable. Alteración pulmonar difusa caracterizada por focos de fibrosis peribronquiales, líneas irregulares y engrosamiento de septos interlobulillares en ambos campos. Bandas pleuroparenquimatosas de predominio basal. No observo panalización. Corazón y vasos mediastínicos de calibre normal, moderada calcificación aórtica y coronaria. No observo derrame pleural ni pericárdico. No observo adenopatías mediastínicas. Leve dilatación del esófago torácico, sugerente de trastorno motor. Las imágenes de abdomen superior muestran pequeños cálculos renales a derecha.

Impresión diagnóstica:
Alteración pulmonar intersticial con elementos de fibrosis, de patrón no consistente con UIP. Ateromatosis cálcica aortocoronaria. Litiasis renal.